Tomografía computada de tórax

Hallazgos:
Tráquea y bronquios principales de calibre normal, permeables. Granuloma calcificado de 3 mm en lóbulo superior izquierdo y un pequeño nódulo de 3mm parcialmente calcificado, posiblemente benigno. No se identifican nódulos pulmonares de aspecto sospechoso No se observan imágenes de condensación. Superficie pleural y pericardio sin alteraciones. Grandes vasos mediastínicos de calibre y trayecto conservados. Corazón de tamaño normal. No se identifican linfonodos mediastínicos ni axilares aumentados de tamaño. Esqueleto torácico sin lesiones de aspecto destructivo ni infiltrativo evidentes.

Impresión:
Control Ca testicular, sin evidencia de diseminación torácica de primario conocido.